Informe de TC de tórax

Hallazgos:
Árbol traqueo-bronquial principal permeable. Bandas atelectásicas subsegmetarias bibasales, de mayor extensión a izquierda. No se observan condensaciones. Nódulos de hasta 4 mm en segmento basal lateral del LID (imágenes 84 y 98), basal posterior del LII (imágenes 84 y 99) segmento posterior del LSD (Imagen 60) y segmento apical LSD (imagen 45) No se observa derrame pleural ni pericárdico. Corazón de tamaño normal. Grandes vasos mediastínicos de trayecto y calibre normales. No se observan linfonodos mediastínicos aumentados de tamaño. Lesiones líticas en cuerpos vertebrales con una lesión de mayor tamaño en T5, y lesiones líticas en la cuarta y quinta costilla derecha, en estas últimas con masa de partes blandas asociado. También se observan lesiones líticas pequeñas en las escápulas.

Impresión:
Lesiones óseas líticas de aspecto metastásico. Pequeños nódulos pulmonares bilaterales de naturaleza indeterminada.